Descripción de hallazgos: Examen técnicamente adecuado, con buena opacificación de la arteria pulmonar y sus ramas. Bases pulmonares parcialmente visualizadas. No se observa defectos de llene en el árbol arterial pulmonar compatibles con trombos. El tronco de la arteria pulmonar mide 23 mm. Cámaras cardiacas de tamaño conservado, con relación VD/VI < 1. Grandes vasos mediastínicos de calibre normal. No se observan linfonodos mediastínicos aumentados de tamaño. Calcificación de linfonodo paratraqueal inferior derecho. No se aprecia derrame pleural ni pericárdico. Vía aérea principal permeable. No se identifica imágenes de condensación ni nódulos sospechosos. Opacidades parenquimatosas en las regiones posteriores de ambos lóbulos inferiores, asociado a atenuación en vidrio esmerilado de predominio basal, posiblemente secundarios a hipoventilación. Pequeño nódulo sólido parcialmente calcificado de 3 mm (imagen 174) en segmento basal lateral del lóbulo inferior izquierdo, benigno. Esqueleto torácico sin lesiones traumáticas ni destructivas.
Impresión diagnóstica: Examen sin evidencia de tromboembolismo pulmonar.